Descripción de hallazgos:
Examen técnicamente adecuado, con buena opacificación de la arteria pulmonar y sus ramas. Tronco la arteria pulmonar y ramas principales derecha e izquierda permeables, no identificando defectos de llene sugerentes de trombos en este estudio no dirigido. La masa de mayor tamaño del lóbulo medio, impresiona amputar una de las ramas subsegmentarias de la arteria pulmonar. Tronco de la arteria pulmonar de 28 mm de diámetro. Corazón aumentado de tamaño, no se observa derrame pericárdico. Grandes vasos mediastínicos de calibre conservado. Arteria subclavia derecha aberrante, como variante anatómica. Calcificaciones parietales aórticas. Adenopatías paratraqueal inferior derecha, hiliares bilaterales y subcarinales sin cambios significativos Vía aérea principal permeable, con marcado engrosamiento parietal difuso. No se observa focos de condensación. Engrosamiento del intersticio axial y periférico liso, asociado opacidades parcheadas bilaterales en vidrio esmerilado, más acentuada que en estudio previo. Nódulos y masas pulmonares bilaterales sólidas de distribución aleatoria , de similar tamaño que en estudio previo, con dominancia de la del segmento basal posterior del lóbulo inferior derecho la cual actualmente mide 40 mm (39 mm en previo) Aumento del derrame pleural bilateral, moderado a derecha y leve a izquierda. Engrosamiento pleural nodular bilateral en ambas bases pulmonares, con un área de mayor engrosamiento en el aspecto basal posteromedial del lóbulo inferior izquierdo. Marcapasos subcutáneo pectoral izquierdo, con extremos de electrodos en orejuela derecha y tercio apical del VD. Grandes masas renales bilaterales sólidas, con áreas hipodensas parcialmente caracterizables.. Esqueleto óseo sin lesiones de aspecto infiltrativo.

Impresión diagnóstica:
Examen sin evidencia de tromboembolismo pulmonar. Nódulos y masas pulmonares bilaterales metastásicas y adenopatías mediastínicas e hiliares conocidas sin cambios significativos. Compromiso intersticial pulmonar bilateral impresiona corresponder a linfangitis carcinomatosa. Ateromatosis aortocoronaria. Cardiomegalia. Aumento del derrame pleural bilateral moderado derecha y leve a izquierda. Nódulo sólido paraverterbal izquierdo. Masas renal izquierda y suprarrenal derecha.